Tomografía computada de tórax

Descripción de hallazgos:
Tráquea y bronquios principales permeables. Ocupación por material hipodenso, probablemente impactación mucosa, de los bronquios segmentarios para LII. Tenues opacidades en vidrio esmerilado parcheadas bilaterales de predominio periférico. Moderado a severo derrame pleural izquierdo con atelectasia pasiva del lóbulo inferior izquierdo. No se demostró realce de las hojas pleurales ni otras evidencia de encapsulamiento. Leve derrame pleural derecho. No se observan nódulos mayores de 5 mm. Vasos mediastínicos de calibre y disposición habitual. Corazón de tamaño normal. No se observa derrame pericardico. No se observan linfonodos mediastínicos aumentados de tamaño. Esqueleto torácico sin lesiones traumáticas ni infiltrativas evidentes. Catéter venoso central derecho con extremo en vena cava superior. Sonda enteral con extremo infra diafragmático.

Impresión:
Moderado a severo derrame pleural izquierdo con atelectasia del LII. Impactación mucosa en bronquios del LII. Tenues opacidades en vidrio esmerilado que pueden ser de origen infeccioso.